Informe de TC de tórax
Descripción de hallazgos: Colección pleural posterior izquierda de similar cuantía que en examen previo, actualmente mide 11 x 11 x 6.5 cm de diámetro. En su interior presenta un nivel hidroaéreo, heterogéneo. El contenido es mayoritariamente denso, lo que puede representar sangre o pus (ha aumentado el componente denso en relación a control previo). Se observa un tubo de drenaje en el interior de la colección. En su trayecto atraviesa el parénquima pulmonar del lobulo inferior En el trayecto de este tubo se observan algunas burbujas aéreas en el espesor del celular subcutáneo, en cuyo espesor se observa una pequeña colección laminar con un espesor de alrededor de 7 mm, delimitado por una fina pared que realza. En las partes blandas adyacentes se observa un aumento de volumen asociado a una disminución de la densidad, que se extiende por la pared tóracica lateral hacia posterior, llegando hacia la línea media, lo que impresiona como edema Resto del examen sin cambios.
Impresión: Control de empiema pleural izquierdo, sin disminución significativa de su tamaño. Imagen sugerente de lesión del parénquima pulmonar del lobulo inferior izquierdo secundario al drenaje. Colección del celular subcutáneo laminar en relación a tubo de drenaje.